Hallazgos: Vía aérea central permeable. El nódulo del lóbulo superior derecho ha aumentado de tamaño, MIde aproximadamente 10 mm en el eje mayor. Ha aparecido un nódulo sólido en el segmento superior del lóbulo inferior derecho de aproximadamente 4 mm. Corazón de tamaño normal. No se observa linfonodos mediastínicos aumento de tamaño. Catéter de quimioterapia con su extremo distal en vena cava superior. Corazón de tamaño normal. Pericardio fino.
Impresión: Nódulos pulmonares compatibles con metástasis, uno de ellos de aparición reciente y otro con aumento de su tamaño